HALLAZGOS: Árbol traqueo-bronquial principal permeable. En el segmento lateral del lóbulo medio se aprecian imágenes de condensación subpleurales asociado a imágenes en vidrio esmerilado, de mayor cuantía que en tomografías de abdomen previas. Otro pequeño foco de vidrio esmerilado en el segmento medial del mismo lóbulo. Pequeños nódulos inespecíficos de 2 mm en el lóbulo superior izquierdo (imágenes 79 y 214). Superficies pleurales y pericardio sin alteraciones. Corazón de tamaño normal. Ateromatosis cálcica coronaria. Grandes vasos mediastínicos de trayecto y calibre normales. Mínimas placas ateromatosas cálcicas marginales en el origen de los vasos supraaórticos. No se observan linfonodos mediastínicos aumentados de tamaño. Esqueleto torácico sin lesiones traumáticas ni infiltrativas evidentes. Nódulos tiroideos hipodensos derechos de hasta 11 mm. Calcificaciones tiroideas intraparenquimatosas.
IMPRESIÓN DIAGNÓSTICA: Condensación periférica del lóbulo medio, de mayor cuantía que en exámenes previos. Entre los diagnósticos diferenciales considerar neumonía organizada. Ateromatosis aortocoronaria. Nódulos tiroideos.